INFORME DE TC DE TÓRAX

DESCRIPCIÓN DE HALLAZGOS:
Vía aérea principal permeable. Leve enfisema pulmonar centrolobulillar. Patrón micronodular en los lóbulos inferiores, de distribución centrolobulillar, intersticial y predominio periférico, la mayoría calcificados, que no ha variado respecto de examen previo. No se observa focos de condensación ni nódulos sospechosos. No se identifica derrame pleural. Grandes vasos mediastínicos de calibre conservado. Extensas placas de ateroma parcialmente calcificadas aórticas y en troncos supraaórticos. Corazón de tamaño normal. Calcificaciones en arterias coronarias y anillo mitral. No se observa adenopatías mediastínicas, sin embargo, algunos linfonodos subcarinales presentan discreta mayor densidad. Esqueleto torácico sin lesiones destructivas. Quistes renales bilaterales. Leve aerobilia.

IMPRESIÓN:
Pequeñas calcificaciones pulmonares basales compatibles con osificación pulmonar dendriforme. Ateromatosis aortocoronaria.